Tomografía computada de tórax

Hallazgos:
En el lóbulo superior derecho se observa un nódulo de 4 mm de aspecto tomográfico indeterminado. Granuloma calcificado en el lóbulo inferior izquierdo y calcificación benigna en el lóbulo superior derecho. No se observan focos de condensación ni signos de enfermedad intersticial. Superficies pleurales normales. Grandes vasos de configuración y calibre conservado. Corazón de tamaño normal. No se observan adenopatías hiliares o mediastínicas.

Impresión:
Pequeño nódulo pulmonar en el lóbulo superior derecho, de aspecto tomográfico indeterminado. Granulomas pulmonares calcificados, benignos.